TOMOGRAFÍA COMPUTADA DE TÓRAX
ANTECEDENTES CLÍNICOS: Post Op obstrucción intestinal - íleo y SIRS mantenido. Se cuenta con tomografía de tórax del 25 de mayo de 2015.
DESCRIPCIÓN DE HALLAZGOS: Examen limitado por artefacto de movimiento respiratorio. Tráquea y bronquios fuentes permeables. Secreciones en tráquea y en bronquio del lóbulo inferior izquierdo. Bronquiolectasias periféricas en el aspecto anterior de ambos lóbulos superiores y extensas bronquiectasias cilíndricas y quísticas, así como también quistes subpleurales de ambos lóbulos inferiores, con mayor compromiso a izquierda y que se mantienen relativamente estables respecto a estudio de 2015. La imagen quística de mayor tamaño alcanza los 20 mm a derecha. Imágenes de consolidación o atelectasia de los segmentos basales de ambos lóbulos inferiores. Discreto engrosamiento liso septal bilateral, más evidentes en lóbulos superiores. Algunas opacidades nodulares mal definidas en el lóbulo superior derecho. Leve derrame pleural bilateral con densidad líquida, mayor a derecha y con un pequeño lóculo intracisural a izquierda. Patrón de atenuación no homogénea del parénquima pulmonar, con menor densidad de estructuras vasculares en algunas áreas hipodensas. Aumento de calibre del tronco de la arteria pulmonar, mide 39 mm. Calcificaciones parietales y elongación de la aorta y de troncos supraaórticos. Dilatación del arco aórtico, que alcanza los 36 mm de diámetro posterior a la emergencia del tronco arterioso braquiocefálico. Corazón aumentado de tamaño con marcada dilatación bi auricular. Calcificaciones coronarias. No se observa derrame pericárdico. Linfonodos mediastínicos paratraqueales superiores e inferiores bilaterales de hasta 10 mm. Linfonodos calcificados subcarinales e hiliares izquierdos. Esqueleto torácico sin lesiones infiltrativas. Acentuados cambios degenerativos en columna dorsal. Tiroides difusamente aumentada de tamaño, con extensión intratorácica al mediastino y múltiples nódulos hipodensos con calcificaciones.
IMPRESIÓN DIAGNÓSTICA: Imágenes de consolidación de aspecto atelectásico en ambos lóbulos inferiores. Un origen infeccioso no es descartable pero parece menos probable. Opacidades nodulares mal definidas en lóbulo superior derecho, que pueden ser de origen inflamatorio infeccioso. Extensas bronquiectasias bilaterales de predominio en lóbulos inferiores, asociadas a algunos elementos de fibrosis, que no han variado significativamente. Cardiomegalia, con dilatación biatrial. Signos de congestión pulmonar. Hallazgos sugerentes de hipertensión pulmonar. Dilatación del arco aórtico, ateromatosis aórtica, coronaria y supraaórtica. Derrame pleural leve bilateral, con un pequeño lóculo intracisural a izquierda. Bocio multinodular con extensión intratorácica.